Tomografía computada de tórax
Descripción de hallazgos: Tráquea y bronquios principales permeables, oclusión del bronquio del lóbulo inferior izquierdo asociada a atelectasia lobar, y coronaria levemente tumefacta central, donde además se observa algunas calcificaciones. Engrosamiento pleural asociado a retracción parenquimatosa del aspecto anterior de la cavidad pleural izquierda, con calcificaciones. En este estudio sin medio de contraste no se demostró adenopatías hiliares o mediastínicas. Corazón y grandes vasos mediastino de calibre y trayecto normales. No se demostró lesiones óseas traumáticas ni destructiva. En la imagen de abdomen superior se observa un nódulo suprarrenal derecho de 2 cm, con densidad espontánea de 50 UH.
Impresión: Atelectasia lobar obstructiva inferior izquierda, requiere descartar lesión neoplásica, se sugiere estudio complementario con broncoscopia y eventual PET CT. Placa pleural a izquierda. Nódulo suprarrenal.